TC de tórax

Hallazgos:
Vía aérea central permeable. No se observa imágenes de condensación. Nódulo calcificado de 2 mm en el segmento ápico posterior del lóbulo superior izquierdo, benigno. No se observa derrame pleural ni neumotórax. Grandes vasos mediastínicos de calibre y trayecto normales. Corazón de tamaño normal. Calcificaciones parietales aórticas. Algunas placas de ateroma en paredes aórticas. No se observa linfonodos mediastínicos mayores de 10 mm. En el lóbulo hepático izquierdo se identifica dos imágenes hipodensas, de aspecto quístico, la mayor de 29 mm.

Impresión diagnóstica:
Ateromatosis aórtica. Imágenes quísticas hepáticas izquierdas.